TC de tórax

Hallazgos:
Cambios postquirúrgicos de reemplazo valvular aórtico y de aorta ascendente con tubo valvulado. Los restantes segmentos de la aorta torácica de calibre conservado. Aumento de atenuación y realce de las partes blandas periaórticas, particularmente a circundantes a la raíz aórtica, donde se identifica una imagen densa de morfología sacular y adyacente al aspecto posterior de la raíz y arteria coronaria izquierda. La imagen descrita mide aproximadamente 30mm x 31 mm sus ejes principales y asocia cambios de aspecto inflamatorio de los tejidos blandos adyacentes. Existe engrosamiento del pericardio y aumento de densidad del tejido adiposo circundante. En particular hacia el aspecto más caudal, se observa la presencia de contenido con densidad cercana al líquido que puede corresponder a una colección inicial y que mide aproximadamente 71 x 52 x 48 mm sus diámetros principales. Árbol traqueo -bronquial principal permeable. No se observan imágenes de condensación ni nódulos sospechosos. Pequeñas atelectasias bibasales. No se identifica derrame pleural. Tronco de la arteria pulmonar de calibre normal. Vasos supraaórticos impresionan de calibre conservado y permeables. No se observan linfonodos mediastínicos aumentados de tamaño. Corazón aumentado de tamaño. Esqueleto torácico sin lesiones infiltrativas evidentes. Dispositivo de marcapaso en región pectoral izquierda, con electrodos continuos y extremos distales de los electrodos en ventrículo y aurícula derechas. Suturas metálicas de esternotomía línea media.

Impresión:
Control de cirugía de reemplazo valvular aórtico y aorta ascendente, con imagen densa adyacente a la raíz aórtica que en este estudio uniifásico podría corresponder a un pseudoaneurisma de flujo lento, a un hematoma espontáneamente denso o un absceso perivalvular. Para mejor caracterización se sugiere estudio gatillado trifásico. Cambios de aspecto inflamatorio del pericardio y de los tejido adyacentes.